INFORME DE TC DE TÓRAX

HALLAZGOS:
Árbol tráqueo-bronquial principal permeable. Algunas impactaciones mucosas en el lóbulo superior derecho. No se observan imágenes de condensación ni nódulos sospechosos. No se identifican derrame pleural ni neumotórax. Corazón de tamaño normal. No se observa derrame pericárdico. Calcificaciones de vasos coronarios. Grandes vasos mediastínicos de calibre trayecto normales. Ateromatosis aórtica y de vasos supraaórticos. No se observa linfonodos mediastínicos ni hiliares aumentados de tamaño. Algunas adenopatías axilares izquierdas de hasta 10 mm. Esqueleto torácico sin lesiones aparecido. Espondilosis dorsal. Vesícula biliar parcialmente distendida, con dos cálculos calcificados en su interior. Lesiones hipodensas renales derechos de 25 mm, probablemente quísticas.

IMPRESIÓN:
Ateromatosis cálcica aortocoronaria y de vasos supraaórticos. Adenopatías axilares izquierdas, inespecíficas. Colecistolitiasis. Lesiones hipodensas renales derechas, probablemente quísticas.